Informe de TC de tórax

Hallazgos:
Tronco de arteria pulmonar dilatado a 33 mm. Las ramas principales e intrapulmonares se aprecian permeables, no hay signos de tromboembolismo pulmonar agudo o crónico. Corazón aumentado de tamaño, dilatación de aurícula izquierda. Los drenajes venosos sistémicos y pulmonares impresionan normales. Vía aérea central es permeable, insuflación pulmonar adecuada. Parénquima pulmonar de arquitectura conservada, atelectasias subsegmentarias bibasales. Vía venosa derecha con extremo en aurícula derecha.

Impresión:
Estudio negativo para tromboembolismo pulmonar. Signos de hipertensión pulmonar, cardiomegalia.